Informe de TC de tórax
Hallazgos: Tráquea y bronquios principales permeables. Persisten las tenues opacidades micronodulares centrolobulillares de periféricas en los lóbulos superiores, sin variaciones significativas, pudieran reflejar bronquiolitis respiratoria por hábito tabáquico. Leve enfisema pulmonar paraseptal. Ha aparecido un nódulo subsólido en el segmento basal anterior del lóbulo inferior derecho, que mide 5 mm (Imagen 201). Superficies pleurales sin alteraciones. Corazón de tamaño normal. No se identifica derrame pericárdico. Grandes vasos del mediastino de calibre conservado. No se observan linfonodos aumentados de tamaño. Catéter reservorio derecho con extremo en la unión cavo atrial. Esqueleto torácico sin lesión de aspecto agresivo.
Impresión: Aparición de pequeño nódulo pulmonar subsólido en el lóbulo inferior derecho. Mínimo enfisema pulmonar.